TC DE TÓRAX

DESCRIPCIÓN DE HALLAZGOS:
Árbol traqueo-bronquial principal permeable. Extenso enfisema pulmonar centroacinar y paraseptal asociado a presencia de bulas subpleurales de predominio apicales derechas, de hasta 7 cm de diámetro. Patrón reticular basal bilateral probablemente en contexto de hipoinsuflación pulmonar. Nódulo pulmonar de 6 mm en segmento apical del LSD. Nódulo de 5 mm en segmento medial del lóbulo medio. Nódulo de 6mm en el segmento apicoposterior del LSI. Nódulos de 4 y mm respectivamente en la periferia del segmento lingular. Nódulo de 14 mm en segmento superior del LII. Pequeñas bandas de aspecto atelectásico subsegmentarias basales bilaterales. Leve derrame pleural izquierdo. Corazón de tamaño normal. Grandes vasos mediastínicos de trayecto y calibre normales. Como variante anatómica se observa origen común de ambas arterias carótidas a nivel del arco aórtico. Linfonodos mediastínicos de tamaño normal. Imagen osteolítica a nivel del cuerpo vertebral T10.

IMPRESIÓN DIAGNÓSTICA:
Extenso enfisema pulmonar centroacinar y paraseptal asociado a bulas múltiples subpleurales de predominio en lóbulos superiores de mayor cuantía a derecha. Nódulos pulmonares de naturaleza indeterminada. Leve derrame pleural izquierdo. Imagen osteolítica a nivel del cuerpo vertebral T10.